TC de tórax

Hallazgos:
Tráquea y bronquios principales permeables, con abundantes secreciones en bronquio fuente derecho y bronquios segmentarios para los lóbulos inferiores y lóbulo medio. Traqueostomía permeable. Focos de condensación peribroncovasculares y periféricos en los lóbulos superiores y lóbulo medio. Foco de condensación y atelectasia de gran parte del lóbulo inferior derecho, mayores que en estudio previo. Atelectasia basal posterior izquierda. Leve derrame pleural derecho. No se observa derrame pericárdico. Corazón de tamaño normal. Ateromatosis cálcica de arterias coronarias. Grandes vasos mediastínicos de trayecto y calibre normales. Ateromatosis cálcica de la raíz aórtica, arco aórtico y aorta descendente. Leve dilatación de arterias bronquiales hasta 3 mm. Ateromatosis cálcica de troncos supraaórticos. Catéter venoso subclavio derecho con extremo distal en vena cava superior. No se observa adenopatías mediastínicas. Linfonodos hiliares derechos levemente aumentados de tamaño. Esqueleto torácico sin lesiones traumáticas ni destructivas.

Impresión diagnóstica:
Neumonía multifocal. Por su distribución, antecedentes clínicos y presencia de secreciones bronquiales, considerar aspiración. Leve derrame pleural derecho. Ateromatosis aortocoronaria y de troncos supraaórticos.